TC de tórax
Hallazgos: Examen técnicamente adecuado, con buena opacificación de la arteria pulmonar y sus ramas. Defectos de lleno arteriales centrales con dilatación del vaso, compatibles con trombos a nivel subsegmentario del segmento anterior del LSD, segmento medial del LM y basal lateral del LID y segmentario a nivel del segmento superior del LID. Focos parcheados de vidrio esmerilado difuso de predominio periférico y basal, algunos de ellos asociados a focos de condensación hacia las bases. Tronco de la arteria pulmonar de 23 mm de diámetro. Cámaras cardiacas de tamaño conservado, con relación VD/VI < 1. Grandes vasos mediastínicos sin alteraciones. Ateromatosis aortocoronaria. No se observan linfonodos mediastínicos aumentados de tamaño. Superficies pleurales y pericardio sin alteraciones. Árbol traqueo-bronquial principal permeable. Esqueleto torácico sin lesiones de aspecto agresivo.
Impresión: Tromboembolismo pulmonar agudo en la regiónes descritas. Neumopatía multifocal altamente sugerente de COVID 19. Ateromatosis aortocoronaria.